Informe de TC de tórax

Hallazgos:
Examen técnicamente adecuado, con correcta opacificación de la arteria pulmonar y sus ramas. No se observa defectos de llenado en el árbol arterial pulmonar. El tronco de la arteria pulmonar mide 26 mm. Corazón de tamaño normal, con relación al VD < VI menor a 1. No se observa engrosamiento ni derrame pericárdico. El resto de los grandes vasos mediastínicos son de trayecto y calibre conservados. No se identifica linfonodos hiliares ni mediastínicos aumentados de tamaño. Árbol traqueo-bronquial principal permeable. No se observa focos de condensación ni nódulos mayores de 5 mm. No se observa engrosamiento ni derrame pleural. Tampoco hay signos de neumotórax. Esqueleto torácico sin evidencia lesión ósea traumática destructiva. Hígado de tamaño normal, con prominencia relativa del lóbulo caudado, de contornos discretamente irregulares y con ensanchamiento cisural, hallazgo que puede estar en contexto de daño hepático crónico.

Impresión:
Examen sin evidencia de tromboembolismo pulmonar.